Tomografía computada de tórax

ANTECEDENTES CLINICOS: Obs EPD. Ca mama 1995 (QMT y RT). Se observa nódulo de 6 mm. de diámetro en el segmento basal anterior del lóbulo inferior derecho. Escasas densidades de atenuación en vidrio esmerilado en la cortical de ambos lóbulos inferiores que desaparecen en decúbito prono, lo que indica que corresponden sólo a fenómenos hipoventilatorios. Opacidad focal de atenuación en vidrio esmerilado en el segmento basal medial del lobulo inferior derecho, que persiste en decúbito prono. El árbol traqueo bronquial principal se observa permeable. Placas de ateromas calcificadas en el arco aórtico y aorta descendente. Calcificaciones en arterias coronarias. Cámaras cardiacas discretamente aumentadas de tamaño. No se observa linfonodos mediastínicos aumentados de tamaño.

Impresión:
Nódulo pulmonar de naturaleza indeterminada. Se sugiere control semestral. Foco de atenuación en el segmento medial del lobulo inferior derecho. Ateromatosis cálcica aórtica y coronaria.